Hallazgos:
Árbol tráqueo-bronquial principal permeable. Como variante anatómica existe un bronquio cardiaco accesorio. Pulmones bien insuflados, sin sombras de condensación ni nódulos. No se observa derrame pleural. No se observa linfonodos mediastínicos aumentados de tamaño. Grandes vasos mediastínicos de trayecto y calibre normal. Corazón de tamaño normal. No se observa derrame pericárdico. El mediastino anterior se encuentra ocupado por remanente tímico.

Impresión:
Examen sin hallazgos patológicos.